Hallazgos:
Árbol traqueo-bronquial principal permeable. No se observa imágenes de condensación. Bandas calcificadas de aspecto cicatricial en el segmento ápico-posterior, sin cambios. Granulomas calcificados bilaterales, menores de 3 mm, sin cambios. No se observa nódulos mayores de 3 mm. Leve engrosamiento y calcificación pleural en relación al segmento basal posterior del lóbulo inferior derecho. No se observa derrame pleural. Corazón de tamaño normal. Pericardio sin alteraciones. Grandes vasos mediastínicos de trayecto y calibre normales, permeables. No se observan linfonodos mediastínicos aumentados de tamaño. Esqueleto torácico sin lesiones traumáticas ni infiltrativas evidentes. Espondilosis dorsal multisegmentaria. Foco de enostosis cabeza humeral derecha. Pequeña hernia hiatal por deslizamiento.

Impresión diagnóstica:
Examen sin hallazgos de metástasis de primario conocido.